Tomografía computada de tórax

Hallazgos:
Tráquea y bronquios principales permeables. En el segmento lateral del lóbulo medio, hacia la periferia se identifica un nódulo sólido de5 mm. Otros tres en el segmento posterior del lóbulo inferior izquierdo de 4 a 6 mm No se observa imágenes de condensación. Opacidades reticulares periféricas, en la periferia de los lóbulos inferiores, que impresionan ser secundarias a hipoventilación. Superficies pleurales lisas. Corazón de tamaño normal. Pericardio sin alteraciones. Superficies pleurales lisas. Grandes vasos mediastínicos de calibre conservado. El tronco de la arteria pulmonar mide 25 mm. Se observan algunas placas de ateroma calcificadas en la aorta torácica. No se identifican linfonodos mediastínicos aumentados de tamaño. Esqueleto óseo sin alteraciones. Pequeña hernia hiatal.

Impresión diagnóstica:
Nódulos sólido n bilaterales, inespecífico. Pequeña hernia hiatal Arteriosclerosis aórtica.